INFORME DE TC DE TÓRAX
HALLAZGOS: Dilatación aneurismática parcialmente trombosada de la aorta torácica, alcanzando 34 mm en la aorta descendente, con un lumen irregular, destacando una saliente de perfil en el arco aórtico, compatible con una úlcera penetrante parcialmente trombosada, sin hematoma asociado. También destaca un engrosamiento de la pared de la aorta descendente, la que impresiona captante de contraste, sin hiperdensidad espontánea categórica en fase no contrastada. También se observan enfermedad ateromatosa aortocoronaria y de vasos supraaórticos. Tronco de la arteria pulmonar de 27 mm de diámetro. El resto de grandes vasos mediastínicos mantiene trayecto calibre conservados. Corazón aumentado de tamaño a expensas de cámaras izquierdas. Linfonodos mediastínicos de tamaño normal. No se observa derrame pleural ni pericárdico. Árbol traqueo-bronquial principal permeable. Areas de vidrio esmerilado peribroncovasculares en lóbulo medio y lóbulo inferior derecho. Bandas atelectásicas en ambas bases pulmonares. No se identifica imágenes de condensación ni nódulos de aspecto sospechoso. Cambios degenerativos de la columna dorsal. No se observan lesiones óseas de aspecto agresivo.
IMPRESIÓN: Dilatación aneurismática de la aorta torácica, de tamaño regular, con una úlcera penetrante en el arco aórtico, sin hematoma asociado. Engrosamiento parietal de la aorta descendente descrito, pudiese estar en contexto de vasculitis. Parece menos probable un hematoma intramural. Indispensable comparar con examen previo. En zona ateromatosa aortocoronaria vasos supraaórticos. Cardiomegalia a expensas de cámaras izquierdas. Áreas de vidrio esmerilado a derecha, posiblemente de origen inflamatorio - Infeccioso.